Descripción de hallazgos: Árbol tráqueo bronquial principal permeable. No se observa focos de condensación. Pequeños nódulos en el pulmón derecho menores de 4 mm, sin cambios respecto a estudio previo. No han aparecido nuevos nódulos. Superficies pleurales y pericardio sin alteraciones. Vasos mediastínicos principales permeables, de calibre conservado. Corazón de tamaño normal. No se observa linfonodos mediastínicos ni hiliares mayores a 10 mm. Pequeña hernia diafragmática posterior izquierda, con contenido adiposo. Nódulos tiroideos bilaterales de hasta 17 mm a izquierda, con extensión al mediastino superior. Esqueleto torácico sin lesiones destructivas.
Impresión: Pequeños nódulos pulmonares derechos, de naturaleza indeterminada, sin cambios con respecto a estudio previo. Nódulos tiroideos.